TC de tórax
Hallazgos: Árbol traqueobronquial principal permeable. Pulmones adecuadamente insuflados, sin imágenes de condensación ni nódulos. Superficies pleurales y pericardio sin alteraciones. Ya no se identifica el derrame pleural a izquierda presente en estudio previo. Corazón de tamaño normal. Grandes vasos mediastínicos de trayecto y calibre normales. Se ha instalado reservorio de quimioterapia subclavio derecho con su extremo distal en vena cava superior. No se observan linfonodos mediastínicos aumentado de tamaño. Esqueleto torácico sin lesiones traumáticas ni destructivas.
Impresión: Examen sin evidencia de metástasis de primario conocido.